Hallazgos:
Vía aérea principal permeable. Leve derrame pleural derecho con densidad de líquido, en el receso posterior y lateral, se acompaña de engrosamiento pleural liso y determina atelectasias periféricas en lóbulo medio y lóbulo inferior derecho, con ascenso del hemidiafragma derecho. No se observa focos de condensación ni nódulos pulmonares de carácter sospechoso. Grandes vasos mediastínicos permeables y de calibre conservado. Corazón de tamaño normal, no se observa derrame pericárdico. Calcificaciones en arterias coronarias. Linfonodos mediastínicos e hiliares normales. Pequeña hernia hiatal por deslizamiento. Exostosis del segundo arco costal anterior derecho. Fractura antigua del quinto arco costal anterior derecho, con seudoartrosis. No se observa lesiones óseas infiltrativas. Leve aumento de tamaño difuso de la glándula tiroides.

Impresión:
Derrame pleural crónico derecho leve, posiblemente residual postraumático. Hernia hiatal. Ateromatosis coronaria.